TOMOGRAFÍA COMPUTADA DE TÓRAX

DESCRIPCIÓN DE HALLAZGOS:
Árbol traqueo-bronquial principal permeable. Pulmones adecuadamente insuflados, sin imágenes de condensación. Nódulo pulmonar subpleural poligonal de 5 mm en el segmento basal ántero-medial del LII. No se observa derrame pleural. Corazón de tamaño normal. Grandes vasos mediastínicos de trayecto y calibre normales. No se observan linfonodos mediastínicos aumentados de tamaño. Esqueleto torácico sin lesiones.

IMPRESIÓN:
Nódulo pulmonar basal izquierdo con aspecto de linfonodo. Examen sin hallazgos patológicos.